Antecedentes: Neumonía COVID Hospitalizada. Disnea residual - Sospecha de Neumonía en organización. Cuenta con estudios previos, incluido tomografía del 29.5.20 Hallazgos Árbol traqueo bronquial principal permeable Significativa disminución de densidad de opacidades en vidrio esmerilado y condensación en todos los lóbulos pulmonares, manteniendo una distribución similar, agregándose distorsión de la arquitectura pulmonar, particularmente en los lóbulos inferiores, con dilatación de estructuras bronquiales. No se observan nódulos sospechosos Superficies pleurales y pericárdica sin alteraciones Corazón de tamaño normal Grandes vasos mediastínicos de calibres y trayectos normales Adenopatías paratraqueal inferior derecha y para aórtica de hasta 13 mm Espondilosis dorsal. No se observan lesiones óseas destructivas
Impresión: Hallazgos compatibles con neumonía viral en evolución con algunos signos sugerentes de organización y/o fibrosis. No es posible precisar si el vidrio esmerilado que persiste corresponde a lesión residual permanente o en regresión. Adenopatías mediastínicas inespecíficas